TC de tórax

Hallazgos:
Examen técnicamente adecuado, con buena opacificación de la arteria pulmonar y sus ramas. No se observan defectos de llene en el árbol arterial pulmonar compatibles con trombos. Tronco de la arteria pulmonar de 22 mm de diámetro. Resto de los grandes vasos mediastínicos sin alteraciones. Cámaras cardiacas de tamaño conservado, con relación VD/VI < 1. Sin derrame pericárdico. No se identifican adenopatías mediastínicas. Vía aérea central permeable. Vidrio esmerilado de distribución periférica y en pequeños focos parcheados en todos los lóbulos pulmonares. Condensación-atelectasias de segmentos basales bilateral. Nódulo sólido de bordes irregulares de 7 mm en língula (imagen 208) Mínimo derrame pleural bilateral, mayor a derecha. No identifico neumotórax. Esqueleto torácico sin lesiones de aspecto erosivo. Nefrolitiasis bilateral, el cálculo de mayor tamaño a izquierda mide 10 mm y 1480 UH. Pequeña hernia hiatal. Clip metálicos en lecho vesicular.

Impresión diagnóstica:
Examen sin evidencias de tromboembolismo pulmonar. Neumonía multifocal con patrón altamente sugerente de COVID-19. Nódulo sólido en língula, indeterminado. Mínimo derrame pleural bilateral. Nefrolitiasis bilateral.